HALLAZGOS: Árbol tráqueo-bronquial principal permeable. Grandes vasos mediastínicos de trayecto y calibre normal. Como variante anatómica normal, se observa nacimiento de la arteria carótida común izquierda a nivel de tronco braquiocefálico derecho. Pulmones bien insuflados, sin sombras de condensación. Imagen lineal de aspecto cicatricial en segmento superior del lóbulo inferior izquierdo. En el parénquima pulmonar del lobulo inferior derecho adyacente a gruesos osteofitos dorsales, se observa reticulado intralobulillar con bronquiolectasias por tracción, compatible con fenómenos locales de fibrosis. Se observa nódulo calcificado de 6mm de diámetro en segmento lateral del lóbulo medio. No se observa derrame pleural. No se observa linfonodos mediastínicos aumentados de tamaño. Corazón de tamaño normal. Se observan múltiples áreas hipodensas bien definidas en hígado. Se observo nódulo tiroídeo izquierdo de 3cm de diámetro
IMPRESIÓN: Nódulo pulmonar calcificado de 6mm en segmento descrito de características benignas Múltiples imágenes hipodensas en hígado de aspecto quístico. Nódulo tiroideo izquierdo.